TC DE TÓRAX

DESCRIPCIÓN DE HALLAZGOS:
Vía aérea principal permeable. No se observa focos de condensación. Imagen quística de 5 mm en el segmento superior del lóbulo inferior izquierdo. No se observa derrame pleural ni neumotórax. Grandes vasos mediastínicos de trayecto y calibre normales. Leve aumento de tamaño del ventrículo derecho. No se observa derrame pericárdico. Linfonodos mediastínicos e hiliares de tamaño normal. Reservorio de quimioterapia en pared torácica anterior derecha con catéter con extremo en vena cava superior.

IMPRESIÓN DIAGNÓSTICA:
Leve aumento de tamaño del ventrículo derecho.